TC de tórax
Descripción de hallazgos: Árbol traqueo-bronquial principal permeable. Extensas áreas de opacidad en vidrio esmerilado y focos de condensación multifocales, que compromete todo los lóbulos pulmonares, predominantemente periféricos y algunos peribroncovasculares. No se observa derrame pleural. Corazón de tamaño normal. Superficie pericárdica sin alteraciones. El tronco de la arteria pulmonar se observa dilatado, mide hasta 32 mm. El resto de los grandes vasos mediastínicos de calibre normal. No se observan linfonodos mediastínicos ni axilares aumentados de tamaño. En el esqueleto torácico no se observan lesiones óseas destructivas. Densidad hepática disminuida en forma difusa. Bazo aumentado de tamaño mide hasta 15 mm en su eje mayor.
Impresión diagnóstica: Neumopatía multifocal, hallazgos altamente sospechosos de neumonía por COVID-19. Tronco de la arteria pulmonar dilatado. Esteatosis hepática. Esplenomegalia.